Informe de TC de tórax

Hallazgos:
Árbol traqueo bronquial principal permeable. Grandes vasos mediastínicos de trayecto y calibre normal. Pulmones adecuadamente insuflados, sin imágenes de condensación ni nódulos mayores a 3 mm. Hay dos pequeñas imágenes nodulares de 2 mm en cada lóbulo superior sin cambios. Enfisema centrolobulillar y paraseptal, de predominio en los lóbulos superiores. No se observa derrame pleural ni neumotórax. No se observa linfonodos mediastínicos aumentados de tamaño. Corazón de tamaño normal. No se observa derrame pericárdico. Espondilosis dorsal.

Impresión:
Enfisema pulmonar centrolobulillar y paraseptal, sin cambios respecto a examen previo.